Informe de TC de tórax

Hallazgos:
Arbol tráqueo bronquial principal permeables. Moderado engrosamiento bronquial bilateral difuso. No se observan bronquiectasias o impactación mucosa de la vía aérea distal. Pulmones adecuadamente insuflados, sin imágenes de condensación ni nódulos mayores a 3 mm. Banda atelectásica basal izquierda. Superficies pleurales y pericardio sin alteraciones. Corazón de tamaño normal. Grandes vasos mediastínicos de trayecto y calibre normales. No se observa linfonodos mediastínicos aumentados de tamaño. Esqueleto torácico sin lesiones.

Impresión:
Signos inflamatorios bronquiales.